INFORME DE TC DE TÓRAX
HALLAZGOS: Árbol tráqueo-bronquial principal permeable. Grandes vasos mediastínicos de trayecto y calibre normal. En este control ya no se observa el catéter migrado a la arteria pulmonar izquierda y rama segmentaria basal posterior, existe permeabilidad de estos vasos que presentan calibre normal. Corazón de tamaño normal. No se observa linfonodos mediastínicos aumentados de tamaño. Pulmones bien insuflados, sin condensaciones ni masas. Pequeño granuloma calcificado basal lateral derecho, sin cambios. No se observa derrame pleural ni pericardico.
IMPRESIÓN: Examen sin signos de extensión intratoraxica de su enfermedad de base. Pequeño granuloma basal derecho sin cambios.